Informe de TC de tórax
Descripción de hallazgos: Árbol traqueo-bronquial principal permeable. Focos de condensación parcheados con algún componente de vidrio esmerilado asociado, distribuidas de forma periférica principalmente y broncovasculares, predominando en lóbulos superiores, con menor compromiso del LM y língula. Opacidades reticulares subpleurales y periféricas de predominio en la regiones medias con respeto relativo de las bases pulmonares. Se asocia a bronquiectasias por tracción. No se observa panalización. Múltiples nódulos calcificados en ambos pulmones, de predominio en los lóbulos superiores. El mayor de ellos mide 4 mm y está ubicado de forma periférica en el segmento posterior del LSD (imagen 73) Corazón de tamaño normal. Grandes vasos mediastínicos de trayecto y calibre normales. No se observan linfonodos mediastínicos aumentados de tamaño. Esqueleto torácico sin lesiones traumáticas ni infiltrativas evidentes.
Impresión diagnóstica: Signos de enfermedad pulmonar intersticial con elementos de fibrosis, con patrón inconsistente con UIP (predominio medio y respeto relativo de senos costofrénicos) Focos de condensación multifocales de predominio en los lóbulos superiores. Considerar dentro de los diagnósticos diferenciales bronconeumonía multifocal y neumonía organizada.